Informe de TC de tórax

Hallazgos:
Corazón de tamaño normal. Moderado derrame pericárdico. Aorta y ramas principales permeables, de calibre normal. Relación VD - VI menor a uno. Tronco de la arteria pulmonar de calibre normal. Se observa permeable, al igual que sus ramas principales y segmentarias. Se observan algunas adenopatías mediastínicas prevasculares y pretraqueal. Se visualiza aumento de atenuación del tejido adiposo mediastínico, con aspecto de edema, sin evidencia de colecciones líquidas. Tráquea y bronquios principales permeables. Opacidades lineales en segmento apical de lóbulo superior derecho y ápico-posterior del lóbulo superior izquierdo, de aspecto secuelar. Pequeños focos de condensación parcheada en ambos lóbulos inferiores, de aspecto atelectásico. Moderado derrame pleural bilateral. No se observa neumotórax. Catéter venoso yugular derecho con su extremo en vena cava superior.

Impresión diagnóstica:
No se observan colecciones mediastínicas. Derrame pericárdico importante. Derrame pleural bilateral de moderada cuantía. Leves fenómenos atelectásicos subsegmentarios en ambas bases.